INFORME DE TC DE TÓRAX
DESCRIPCIÓN DE HALLAZGOS: Árbol tráqueo-bronquial principal permeable. Pulmones bien insuflados, sin imágenes de condensación. Persiste sin cambios nódulo subpleural de 4 mm en segmento anterior del LSD. Múltiples Nódulos de entre 2 y 5 mm agrupados peribronquiales en segmento posterior del LSD, no evidentes en estudio previo. Clips quirúrgicos paravertebrales derechos, asociado a banda atelectásica del segmento basal posterior del LID. No se observa derrame pleural. No se observa linfonodos mediastínicos aumentados de tamaño. Aorta ascendente mide 4,5 cm. Corazón de tamaño normal. Calcificaciones coronarias. Se mantiene imagen sugerente de hemangioma en cuerpo de T5 y T10.
IMPRESIÓN: Nódulos agrupados en segmento posterior del LSD, podrían corresponder a foco inflamatorio, se sugiere controlar. Nódulo subpleural derecho, sin cambios. Dilatación de la aorta ascendente, ateromatosis aortica.